Tomografía computada de tórax
Descripción de hallazgos: Examen técnicamente adecuado, con buena opacificación de la arteria pulmonar y sus ramas. No se observan defectos de llene en el árbol arterial pulmonar compatibles con trombos. Tronco de la arteria pulmonar de 34 mm de diámetro. Dilatación de la aorta ascendente de hasta 45 mm. Ateromatosis aortica y coronaria parcialmente calcificada. Dilatación de la aurícula izquierda. No observe derrame pericárdico. No identifico adenopatías mediastínicas, hiliares ni axilares. No observo derrame pleural ni neumotórax. Árbol traqueo-bronquial principal permeable. No observo focos de condensación. Algunas bandas atelectásicas en lóbulos inferiores y língula. No se observa nódulos pulmonares de aspecto sospechoso. Esqueleto torácico sin lesiones de aspecto agresivo. Acuñamiento anterior del cuerpo vertebral T11. Marcapasos pectoral izquierdo con electrodo en el ápex del ventrículo derecho. Aumento de tamaño del lóbulo tiroideo derecho a expensas de un nódulo con pequeñas calcificaciones de 17 mm. Diverticulos de colon, sin signos de complicación en sus segmentos visibles.
Impresión diagnóstica: Examen sin evidencias de tromboembolismo pulmonar. Dilatación de la arteria pulmonar y de la aorta ascendente. Ateromatosis aortocoronaria. Nódulo tiroideo derecho. Dilatación de aurícula izquierda.